Antecedentes clínicos: Sospecha de neumonía versus derrame tabicado, ¿empiema?. Resección de tumor costal derecho.
Descripción de hallazgos: Vía aérea principal permeable. Moderado a extenso derrame pleural derecho loculado hacia superior, con engrosamiento y realce de las hojas pleurales, presenta varias burbujas de gas en su interior y se extiende a la pared torácica, alcanzando el plano muscular superficial paravertebral derecho a nivel de la vértebra T6. Existe un trayecto lineal con algunas burbujas de gas que alcanza el plano cutáneo dorsal, posiblemente en relación a trayecto de tubo de drenaje. Mínimo enfisema subcutáneo pectoral y escapular derecho. Leve neumotórax derecho. Atelectasia completa del lóbulo inferior derecho y de parte del lóbulo medio y lóbulo superior derecho. Pulmón izquierdo sin alteraciones. Grandes vasos mediastínicos permeables y de calibre conservado. Corazón de tamaño normal, no se observa derrame pericárdico. Linfonodos mediastínicos normales. Colateral venosa pectoral derecha, inespecífica. Cálculo calcificado en el lumen vesicular, vesícula sobredistendida, sin cambios inflamatorios del tejido adiposo adyacente. Signos de resección de arcos costales posteriores derechos. Puentes óseos entre octavo y noveno arcos costales anteriores izquierdos y entre quinto y sexto arcos derechos anteriores.
Impresión: Derrame pleural complicado derecho moderado a severo, con extensión al plano muscular paravertebral dorsal derecho, según lo descrito. Leve neumotórax derecho. Cambios postquirúrgicos costales derechos. Atelectasia del lóbulo inferior derecho. Colelitiasis.